Tomografía computada de tórax

Hallazgos:
Árbol traqueo-bronquial principal permeable. No se observan focos de condensación ni nódulos mayores de 3 mm. Pequeño nodulo del segmento apicoposterior del LSI, sin cambios (imagen 143). Moderado enfisema centroacinar. Fina banda atelectásica basal derecha. Superficies pleurales y pericardio sin alteraciones. Corazón de tamaño normal. Grandes vasos mediastínicos de trayecto y calibre normales. Placas de ateroma parcialmente calcificadas en todo el trayecto de la aorta torácica. No se observan linfonodos mediastínicos aumentados de tamaño. Catéter de quimioterapia en región pectoral izquierda, con extremo distal en vena cava superior. Esqueleto torácico sin lesiones. Espondilosis dorsal.

Impresión diagnóstica:
Sin evidencia diseminación torácica de primario conocido. Ateromatosis aórtica.